DESCRIPCIÓN DE HALLAZGOS: Examen técnicamente limitado por artefacto de movimiento del paciente. Adecuado contraste del tronco pulmonar. No se observa defectos de llene en las ramas arteriales pulmonares principales ni lobares. Tronco de la arteria pulmonar de 24 mm de diámetro. Cámaras cardiacas de tamaño conservado, con relación VD/VI < 1. Restantes vasos mediastínicos sin alteraciones. No se observa linfonodos mediastínicos aumentados de tamaño. No se observa derrame pleural significativo. Pericardio sin alteraciones. Árbol traqueo-bronquial principal permeable. Pulmones sin imágenes de condensación ni nódulos sospechosos. Atelectasias basales bilaterales. Esqueleto torácico sin lesiones traumáticas ni infiltrativas evidentes. Sonda enteral con extremo distal en el fondo gástrico. Nódulo hipodenso en el lóbulo tiroideo derecho de 14 mm.
IMPRESIÓN DIAGNÓSTICA: Examen sin evidencias de tromboembolismo pulmonar en las condiciones descritas. Atelectasias basales bilaterales. Nódulo tiroideo derecho.